Descripción de hallazgos:
Han aparecido focos de relleno alveolar y vidrio esmerilado parcheados en el lóbulo superior derecho, de predominio periférico. También ha aparecido condensación y vidrio esmerilado en el lóbulo inferior derecho, con aumento de la atelectasia de este lóbulo. La masa cavitada del lóbulo medio de similar tamaño, con menor contenido aéreo central. Derrame pleural derecho leve, mayor que en examen previo y laminar izquierdo. No se observa neumotórax. Persiste la masa adenopática hiliar y mediastínica derecha que obstruye el bronquio fuente ipsilateral. Leve aumento de tamaño de una adenopatía prevascular izquierda, de 13 de 15 mm. Resto sin variaciones significativas.